TOMOGRAFÍA COMPUTADA DE TÓRAX

DESCRIPCIÓN DE HALLAZGOS:
Árbol tráqueo-bronquial principal permeable. Secreciones en bronquio fuente derecho. Pulmones marcadamente hipoinsuflados. Focos de relleno alveolar en el segmento ápico posterior izquierdo y superior del lóbulo inferior derecho. Se ha reexpandido parcialmente la atelectasia del lóbulo inferior izquierdo, persistiendo atelectasia del segmento basal posterior. Persiste atelectasia casi total del lóbulo inferior derecho. Persiste leve derrame pleural bilateral. Pericardio sin alteraciones. Corazón aumentado de tamaño. Imágenes de stent en arteria circunfleja y descendente anterior. Grandes vasos mediastínicos de calibre y trayecto normal. Defecto de llene en la vena yugular interna derecha, con aspecto de un trombo parcialmente oclusivo.. No se observa linfonodos mediastínicos aumentado de tamaño. Sonda enteral con extremo distal infradiafragmático.

IMPRESIÓN:
Leve derrame pleural bilateral, sin cambios significativos, asociado a atelectasias del lóbulo inferior derecho y segmentaria del lóbulo inferior izquierdo. Pequeños focos de condensación en el lóbulo superior izquierdo y segmento superior del lóbulo inferior derecho, no visibles en estudio previo. Defecto de llene en la vena yugular interna derecha compatible con un trombo.